INFORME DE TC DE TÓRAX
DESCRIPCIÓN DE HALLAZGOS: Vía aérea principal permeable. No se observa imágenes de condensación. Persiste nódulo pulmonar de 6 mm en el segmento basal lateral del lóbulo inferior izquierdo, sin variaciones de tamaño respecto a estudios previos. No han aparecido nuevos nódulos No se observa derrame pleural ni neumotórax. Grandes vasos mediastínicos de calibre normal. Corazón de tamaño normal. Linfonodos mediastínicos de tamaño normal. Pequeña hernia diafragmática posterior derecha, con contenido adiposo. Imagen focal hepática hipodensa de 10 mm, posiblemente quística. Calcificación de 4 mm en la región mamaria derecha.
IMPRESIÓN DIAGNÓSTICA: Nódulo pulmonar izquierdo estable en tamaño por casi 2 años, comportamiento sugerente de nódulo benigno.